INFORME DE TC DE TÓRAX

DESCRIPCIÓN DE HALLAZGOS:
Arbol tráqueo bronquial principal de calibre conservado y permeable. No se identifican masas pulmonares. No hay derrame pleural ni neumotórax. Aorta torácica, tronco de arteria pulmonar y troncos arteriales supraaórticos de calibre conservados. Corazón de tamaño normal sin derrame pericárdico. No hay adenopatías mediastínicas.

IMPRESIÓN DIAGNÓSTICA:
Examen sin evidencias de diseminación secundaria intratorácica.